Informe de TC de tórax

Hallazgos:
Examen limitado por artefacto de movimiento. Se logra adecuado contraste a nivel de arteria pulmonar y sus ramas segmentarias. No se identifican defectos de llene endoluminales compatibles con trombos. Arteria pulmonar de calibre normal, mide hasta 30 mm de diámetro máximo. La relación ventrículo derecho - ventrículo izquierdo es igual a 1. Aorta toráxica, troncos arteriales supra aorticos y arteria pulmonar de calibre normales y permeables. Corazón aumentado de tamaño, sin derrame pericardico. Árbol tráqueo-bronquial principal de calibre normal y permeable. Pulmones bien insuflados, sin condensación. Finas bandas atelectásicas bibasales. Nódulo de 2 mm en el segmento posterior derecho, de naturaleza indeterminada. Nódulo de 4 mm en segmento lateral del lóbulo medio, de naturaleza indeterminada. No hay derrame pleural ni neumotórax. No se observa linfonodos mediastínicos mayores a 10 mm.

Impresión:
Examen negativo para tromboembolismo pulmonar actual. Nódulos pulmonares derechos de naturaleza indeterminada. Cardiomegalia.